Hallazgos: Contraste adecuado de la arteria pulmonar y sus ramas, no se observaron defectos de llenado compatibles con trombos. Tronco arterial pulmonar de calibre normal. Corazón de tamaño normal. No se observa derrame pericárdico. Se ha resuelto el derrame pleural. No se observaron adenopatías. Vía aérea principal permeable. El compromiso pulmonar permanece similar en extensión y distribución. Pulmones disminuidos de volumen. El resto del examen sin nuevos hallazgos que consignar.